INFORME DE TC DE TÓRAX

HALLAZGOS:
En relación el arco posterior de la 8° costilla derecha se observa una extensa masa osteolítica, de 120 x 40 mm, que expande y destruye la cortical, extendiéndose y comprometiendo el borde inferior de la 7° costilla, cuerpos vertebrales y elementos posteriores de D7 y D8, con invasión del neuroforamen D7-D8 y del canal raquídeo, determinando acentuada compresión del cordón medular. La masa también se extiende hacia las partes blandas dorsales derechas, sin un claro plano de clivaje con los músculos dorsales. Tras el uso de contraste la masa muestra realce y un área hipovascular. Se asocia a adenopatías retrocrurales, paravertebrales, intercostales y axilares derechas y paraaórtica izquierda. Árbol traqueo-bronquial principal permeable, con escasas secreciones en tráquea. No se observa imágenes de condensación. Dos nódulos pulmonares sólidos subpleurales de hasta 4 mm en LID y LM (imágenes 216 y 244). Leve derrame pleural derecho asociado a atelectasias subsegmentarias basales ipsilaterales. Pericardio sin alteraciones. Corazón de tamaño normal. Grandes vasos mediastínicos de trayecto y calibre normales. Hernia hiatal por deslizamiento. Litiasis renal derecha de 4,5 mm, sin hidronefrosis. Nódulo sólido suprarrenal izquierdo de 10 mm.

IMPRESIÓN DIAGNÓSTICA:
Extensa masa de aspecto neoplásico en pared torácica dorsal derecha, con compromiso vertebral, de neuroforámenes y del canal raquideo, asociada a adenopatías mediastínicas bilaterales, intercostales y axilares derechas. Por su aspecto el diagnóstico diferencial debe considerar una lesión de origen sarcomatoso. Pequeños nódulos pulmonares de aspecto indeterminado. Nódulo sólido suprarrenal izquierdo que puede ser de origen secundario. Hernia hiatal. Litiasis renal derecha no obstructiva.